TOMOGRAFÍA COMPUTADA DE TÓRAX
HALLAZGOS: Árbol traqueo-bronquial principal permeable. Sin imágenes de condensación ni nódulos mayores de 5 mm. Derrame pleural leve bilateral asociado a atelectasias subsegmentarias de segmentos posteriores de los lóbulos inferiores. Corazón de tamaño normal. Pericardio sin alteraciones. Grandes vasos mediastínicos de trayecto y calibre normales. El tronco de la arteria pulmonar mide 26 mm. No se observa linfonodos mediastínicos aumentados de tamaño. Esqueleto torácico sin lesiones.
IMPRESIÓN: Leve derrame pleural bilateral.